TC DE TÓRAX
DESCRIPCIÓN DE HALLAZGOS: Se logra adecuado contraste a nivel de arteria pulmonar y ramas segmentarias. No se observan defectos de llene sugerentes de trombos. Arteria pulmonar a nivel de la bifurcación con leve aumento de calibre, mide hasta 30 mm. Cámaras cardiacas de tamaño normal, sin desviación de septo y con relación VD/VI menor a 1. Grandes vasos mediastínicos de trayecto y calibre normal. Ateromatosis aórtica. Foco de condensación de aspecto atelectásico del segmento posterior del lóbulo superior derecho y de los segmentos basales del lóbulo inferior derecho. Nódulos pulmonares bilaterales hipercaptantes de contraste. El de mayor tamaño en el segmento basal posterior izquierdo mide 15 mm. Moderado derrame pleural derecho. Incontables adenopatías mediastínicas e hiliares bilaterales las que determinan disminución de calibre de ambos bronquios principales, de mayor cuantía a derecha, amputación del bronquio para el segmento posterior del lóbulo superior derecho y aparente invasión de la vena cava superior. Adenopatías supraclavicular izquierda de hasta 30 mm. Múltiples lesiones con densidad de partes blandas de aspecto metastásico en la columna dorsal, costillas y escápulas. La de mayor tamaño mide 37 x 28 mm en el arco anterior de la séptima costilla derecha. Múltiples lesiones hepáticas de aspecto secundario, la de mayor tamaño en el segmento IVb, mide 25 x 24 mm
IMPRESIÓN: Examen negativo para tromboembolismo pulmonar. Extensa enfermedad metastásica tóraco-abdominal de primario conocido, con compromiso pulmonar, hepático, mediastínico y óseo. Focos de condensación - atelectasias derechas. Moderado derrame pleural derecho. Ateromatosis aórtica.